TC de tórax

Descripción de hallazgos:
Cánula de traqueostomía a 31 mm de la carina. Se ha definido una opacidad en vidrio esmerilado periférica del segmento anterior del lóbulo superior derecho. Menor compromiso atelectásico caracterizado por resolución de las consolidaciones en la língula y disminución en el lóbulo inferior derecho, persistiendo bandas subsegmentarias. Persiste la atelectasia pasiva lobar inferior izquierda, con algunas imágenes de ocupación bronquial por contenido en bronquios segmentarios de este lóbulo. Nódulos pulmonares derechos y uno otro izquierdo, sin cambios. Derrame pleural bilateral, moderado a izquierda y leve a derecha, sin cambios. Corazón de tamaño normal sin signos de sobrecarga ventricular derecha. Pericardio fino. Tronco de la arteria pulmonar de calibre normal. En este estudio no angiográfico se identifica un defecto de llene de una rama subsegmentaria de la arteria pulmonar para el segmento basal posterior derecho. Dos vías venosas centrales izquierdas con extremos insinuados en vena cava superior. Fracturas costales bilaterales, con formación de algunos puentes óseos como signos de consolidación inicial. Sonda enteral en posición infradiafragmática. El resto del estudio no presenta nuevos hallazgos que consignar.

Impresión:
Disminución del compromiso atelectásico, con reexpansión de la língula y menores de atelectasias en el lóbulo inferior derecho. Atelectasia lobar inferior izquierda, sin cambios. Nódulos pulmonares derechos, que no han variado. Pequeño tromboembolismo pulmonar subsegmentario basal posterior derecho, sin signos de sobrecarga del VD y de aspecto reciente. Parece menos probable que sea por artefacto de flujo.